Informe de TC de tórax

Hallazgos:
Árbol traqueo-bronquial principal permeable. Patrón reticular difuso de distribución subpleural, mayor en las bases pulmonares, asociado a bronquioloectasias por tracción e imágenes quísticas tipo “panal de anejas” mayor en las bases pulmonares. Leve enfisema paraseptal y centrolobulillar. No se observan imágenes de condensación. Superficies pleurales y pericardio sin alteraciones. Corazón de tamaño normal. Calcificación valvular aórtica y de válvula mitral. Hipertrofia lipomatosa del septum interauricular.. Lipomatosis mediastínica. Grandes vasos mediastínicos de calibre y trayecto normales. Ateromatosis aortica leve y coronaria. Linfonodo peri esofágico derecho aumentado de tamaño, mide 10 mm. No se observan otros linfonodos aumentados de tamaño. Esqueleto torácico sin lesiones traumáticas ni infiltrativas evidentes.

Impresión:
Signos de enfermedad pulmonar difusa, con patrón de UIP. Enfisema pulmonar leve. Ateromatosis aortica y coronaria.